TC de tórax
Hallazgos: Árbol traqueo-bronquial principal permeable. No se observa focos de condensación ni nódulos de carácter sospechoso. Bandas atelectásicas subsegmentarias en el lóbulo medio y língula. Superficies pleurales y pericardio sin alteraciones. Corazón de tamaño normal. Grandes vasos mediastínicos de calibre y trayecto normales. Placas de ateromas en la aorta descendente y raíz aórtica. No se observa linfonodos mediastínicos aumentados de tamaño. Esqueleto torácico sin lesiones infiltrativas evidentes. Fractura antigua del cuerpo del esternón. Hernia diafragmática posterior derecha con contenido adiposo, sin signos de complicación.
Impresión: Ateromatosis aorto-coronaria.